Tomografía computada de tórax

Hallazgos:
Vía aérea principal permeable. No se observa focos de condensación ni nódulos pulmonares de morfología sospechosa. Leve enfisema pulmonar paraseptal. Derrame pleural laminar izquierdo. Grandes vasos mediastínicos permeables y de calibre conservado. Placas de ateroma parcialmente calcificadas parietales aórticas. Corazón de tamaño normal. No se observa adenopatías mediastínicas. Linfonodo hiliar derecho de 8 mm, inespecífico. Linfonodos mediastínicos e hiliares derechos calcificados. No se observa lesiones óseas de carácter destructivo.

Impresión:
Derrame pleural laminar izquierdo. Leve enfisema pulmonar. Ateromatosis aórtica.